TOMOGRAFÍA COMPUTADA DE TÓRAX

HALLAZGOS:
Árbol traqueobronquial principal permeable. No se observan focos de condensación ni nódulos pulmonares sospechosos. Superficies pleurales y pericardio sin alteraciones. Corazón de tamaño normal. Grandes vasos mediastínicos de calibre y trayecto conservado. No identifico linfonodos mediastínicas aumentado de tamaño. Esqueleto torácico sin evidencia de lesión traumática ni infiltrativa.

IMPRESIÓN DIAGNÓSTICA:
Examen sin evidencia de diseminación torácica de primario conocido.